INFORME DE TC DE TÓRAX

HALLAZGOS:
Árbol traqueo-bronquial principal permeable, con algunas impactaciones mucosas. Discreto reticulado intralobulillar periférico, bilateral, con bronquiectasias y bronquiolectasias escasas, principalmente en bases pulmonares, sin panalización evidente. Nódulo subpleural de 4 mm ubicado en el segmento anterior del lóbulo superior derecho. Otro pequeño nódulo triangular adyacente al plano cisural izquierdo de 4 mm. Superficies pleurales y pericardio sin alteraciones. Electrodo epipericárdico. Corazón de tamaño normal. Grandes vasos mediastínicos de trayecto y calibre normales. Placas ateromatosas calcificadas en arco aórtico, vasos supraaórticos y coronarios. Se observan múltiples adenopatías hiliares, mediastínicas y axilares bilaterales, destacando una a nivel paratraqueal inferior derecho, de 14 mm y axilar derecho de 15 mm en el eje menor. Alambres de esternotomía, continuos. Resto del esqueleto torácico sin lesiones traumáticas ni infiltrativas evidentes.

IMPRESIÓN:
Signos de enfermedad pulmonar intersticial difusa con elementos de fibrosis, sin panalización evidente. Considerar NSIP. Nodulillos subpleurales, que puede corresponder probablemente a linfonodos. Múltiples adenopatías hiliares, mediastínicas y axilares bilaterales. Ateromatosis aortocoronaria.